TC de tórax

Hallazgos:
Vía aérea principal permeable. No se observa imágenes de condensación. Fenómenos atelectásicos en língula y lóbulos inferiores. Pequeños nódulos pulmonares bilaterales menores de 4 mm. No se observa derrame pleural ni neumotórax. Grandes vasos mediastínicos de calibre normal. Corazón de tamaño normal. Linfonodos mediastínicos de tamaño normal. Nódulo hipodenso tiroideo izquierdo sin cambios. Catéter venoso subclavio derecho con extremo en vena cava superior.

Impresión diagnóstica:
Examen sin evidencias de neumonia y sin variaciones significativas respecto a estudio previo.